Informe de TC de tórax
Descripción de hallazgos: Examen técnicamente adecuado, con buena opacificación de la arteria pulmonar y sus ramas. No se observan defectos de llene en el árbol arterial pulmonar compatibles con trombos. Flujo enlentecido en las arterias para los segmentos posterior del lóbulo superior derecho y basal posterior del lóbulo inferior ipsilateral. Tronco de la arteria pulmonar de 26 mm de diámetro. Corazón aumentado de tamaño a expensas del VI, con relación VD/VI < 1. Marcapasos superficial al músculo pectoral izquierdo, con dos electrodos con los extremos distales en la orejuela y en ventrículo derecho. Grandes vasos mediastínicos sin alteraciones. Calcificaciones parietales aórticas. Trombosis de la vena yugular derecha, que se extiende hasta la llegada de la vena subclavia ipsilateral. No se observan linfonodos mediastínicos aumentados de tamaño. Derrame pleural bilateral, leve a izquierda y moderado a derecha. Árbol traqueo-bronquial principal permeable. Engrosamiento bronquial bilateral. Pulmones poco insuflados, con atelectasia parcial del lóbulo inferior derecho y en el segmento posterior del lóbulo superior ipsilateral. Pequeña condensación apical derecha, segmento superior de los lóbulos inferiores y opacidades en vidrio esmerilado pulmones de predominio central. Esqueleto torácico sin lesiones traumáticas ni destructivas. Masa sólida cervical inferior derecha.
Impresión: Examen sin evidencias de tromboembolismo pulmonar. Cardiomegalia. Derrame pulmonar bilateral mayor a derecha. Pequeñas condensaciones y opacidades en vidrio esmerilado en ambos pulmones, que sugieren edema pulmonar.